TOMOGRAFÍA COMPUTADA DE TÓRAX

HALLAZGOS:
Árbol traqueo bronquial y principal permeable. Pulmones adecuadamente insuflados, sin imágenes de condensación. Se observa un nódulo de 6 mm de diámetro mayor ubicado en el segmento lateral del lóbulo inferior derecho, de bordes bien definidos, sin calcificaciones y ubicado a aproximadamente 6 mm de distancia del borde pleural de la pared torácica. Banda atelectásica subsegmentaria de la língula inferior. Superficies pleurales y pericardio sin alteraciones. Corazón de tamaño normal. Grandes vasos mediastínicos de trayecto y calibre normales. El tronco de la arteria pulmonar mide 27 mm. No se observan linfonodos mediastínicos aumentados de tamaño. Esqueleto torácico sin lesiones.

IMPRESIÓN DIAGNÓSTICA:
Nódulo pulmonar del segmento lateral del lóbulo inferior derecho de similar tamaño según lo referido en la orden médica.